Hallazgos: Vía aérea permeable, con tubo traqueal en su interior a 34 mm de la carina. Persiste extenso foco de condensación de LSD, con reemplazo de algunas áreas de relleno alveolar por vidrio esmerilado. Han aparecido algunas aéreas de menor densidad, que no realzan con el medio de contraste y con imágenes redondeadas aéreas en su espesor que corresponden a cavidades. Focos de condensación en lóbulo medio y lóbulo inferior derecho de menor tamaño. El compromiso pulmonar izquierdo no ha variado significativamente. Ha aumentado el derrame pleural bilateral. Superficies pleurales normales. Corazón, vasos y linfonodos del mediastino sin cambios. Sonda enteral intraesofagica llegando a estomago. Catéter subclavio derecho con su extremo distal a nivel de vena cava superior.
Impresión: Compromiso alveolar multifocal según lo descrito, compatible con neumonía necrotizante en el lóbulo superior derecho. Derrame pleural bilateral de mayor cuantía.